TC de tórax

Descripción de hallazgos:
Se observa signos de daño pulmonar crónico en la mitad inferior de ambos pulmones. En el segmento superior del lóbulo inferior derecho se observa una banda fibrosa con retracción. En en el lóbulo medio y ambos lóbulos inferiores se visualiza engrosamiento y dilatación bronquial, moderado enfisema con disminución de la vascularización para estos segmentos lo que es más destacado en el lóbulo inferior derecho. En las regiones superiores de ambos pulmones se observa escaso enfisema centrolobulillar. Pequeños nódulos pulmonares menores de 4 mm. No se observan focos de condensación. Leve derrame pleural bilateral mayor a izquierda. En las regiones apicales de ambos pulmones se visualizan algunos septos engrosados. Grandes vasos de trayecto y calibre normal. Placas de ateroma calcificadas en la pared aórtica. Corazón aumentado de tamaño. Pericardio sin alteraciones. Linfonodos hiliares y mediastínicos normales.

Impresión:
Signos de daño pulmonar crónico en la mitad inferior de ambos pulmones con moderado enfisema, cambios obstructivos de la vía aérea y dilatación bronquial. Enfisema pulmonar. Leve derrame pleural bilateral y algunos septos engrosados sugieren algún grado de congestión vascular. Cardiomegalia. Ateroesclerosis aórtica.